Tomografía computada de tórax

Descripción de hallazgos:
Árbol tráqueo-bronquial principal permeable. Grandes vasos mediastínicos de trayecto y calibre normal. Numerosos nódulos pulmonares bilaterales, en general no mayores de 5 mm de diámetro y mayoritariamente en relación al extremo distal de estructuras vasculares intralobulillares. También se observa numerosos nódulos subpleurales. Un bronquio subsegmentario basal posterior izquierdo se observa ocupado por una imagen nodular de aproximadamente 8 mm de diámetro. No se observa derrame pleural. No se observa linfonodos mediastínicos aumentados de tamaño. Adenopatía hiliar izquierda de 11 mm de diámetro. Corazón de tamaño normal.

Impresión:
Nódulos pulmonares bilaterales compatibles con metástasis. Nódulo endobronquial subsegmentario basal posterior izquierdo. Adenopatía hiliar izquierda.